Informe de TC de tórax
Antecedentes clínicos de tu carcinoide pulmonar operado. Nódulos en vidrio esmerilado del lóbulo inferior derecho y lóbulo medio en control. Se dispone de tomografía computada del 3 de septiembre del 2018. Hallazgos. Tráquea y bronquios de calibre normal, permeables. Resolución parcial de nódulo en vidrio esmerilado en segmento superior del lóbulo inferior derecho, que evidencia menor densidad y mide aproximadamente 13 mm siendo previamente de 24 mm. Menor densidad del área en vidrio esmerilado en segmento lateral del lóbulo medio. Signos de lobectomía superior izquierda. Bandas atelectásicas basales izquierdas, sin variación. No se han agregado lesiones nodulares pulmonares sospechosas ni áreas de condensación. No se identifica derrame pleural. Corazón de tamaño normal. Arteria pulmonar de calibre conservado de 20 mm. Aorta de calibre y trayecto normales. No se identifica adenopatías en mediastino. No se han agregado lesiones óseas. Esteatosis hepática difusa. Pequeño cálculo vesicular calcificado de 2 mm no visible en estudio previo.
Impresión: Resolución significativa de nódulos en vidrio esmerilado pulmonares derechos. Colelitiasis. Esteatosis hepática difusa. Resto sin variación.